Hallazgos: Examen técnicamente adecuado, con buena opacificación de la arteria pulmonar y sus ramas. No se observan defectos de llene en el árbol arterial pulmonar compatibles con trombos. Tronco de la arteria pulmonar de 22 mm de diámetro. Cámaras cardiacas de tamaño conservado, con relación VD/VI < 1. Grandes vasos mediastínicos sin alteraciones. Catéter subclavio derecho, con extremo distal en VCS. No se observan linfonodos mediastínicos aumentados de tamaño. Árbol traqueo-bronquial principal permeable. Derrame pleural derecho loculado, con realce de las hojas pleurales, que determina atelectasia pasiva parcial del LID. Atelectasia subsegmentaria basal izquierda. No se observan imágenes de condensación ni nódulos sospechosos. Resto sin cambios.
Impresión diagnóstica: Examen sin evidencias de tromboembolismo pulmonar. Derrame pleural derecho loculado, con las características de un empiema. Atelectasia bibasales, mayor a derecha.